Tomografía computada de tórax

Hallazgos:
Árbol traqueo-bronquial principal permeable. Pulmones adecuadamente insuflados. No se observa imágenes de condensación. Nódulo paracisural derecho de 6 mm, sin cambios respecto a examen previo. No han aparecido otros nódulos. Superficies pleurales y pericardio sin alteraciones. Corazón de tamaño normal. Grandes vasos mediastínicos de trayecto y calibre normales. Ateromatosis aortica y coronaria. No se observa linfonodos mediastínicos aumentados de tamaño. Esqueleto torácico sin lesiones traumáticas ni destructivas. Reservorio de quimioterapia en región pectoral derecha con extremo distal insinuado en aurícula derecha.

Impresión:
Examen sin evidencia de diseminación intratorácica. Nódulo pulmonar derecho sin cambios respecto a examen previo. Ateromatosis cálcica aortocoronaria.